Descripción de hallazgos:
Árbol traqueobronquial principal permeable. No se observan imágenes de condensación. Nódulo sólido de 3 y 4 mm en los segmentos anterior (imagen 132) y apical (imagen 144) del lóbulo superior derecho, Nódulo de 4 mm en el segmento medial del lóbulo medio, Nódulos de 5 y 7 mm en el segmento basal lateral del LID (imagen 198 y 259 respectivamente), Nódulo de 5mm en el segmento anterior del LSI (imagen 155). Moderado enfisema centrilobulillar y paraceptal de ambos lóbulos superiores. Superficie pleural normal. Grandes vasos mediastínicos de calibre trayecto normales. Ateromatosis cálcica de arco aórtico y vasos coronarios. Corazón de tamaño normal. Leve engrosamiento pericárdico y calcificación en su región anterior. No se observan linfonodos mediastínicos ni hiliares aumentadas de tamaño. Cambio degenerativo de columna dorsal. Acuñamiento anterior de cuerpos vertebrales de T7 y T8. Colelitiasis como hallazgo incidental.

Impresión diagnóstica:
Moderado enfisema centrilobulillar y paraseptal de ambos lóbulos superiores. Nódulos pulmonares bilaterales, de naturaleza indeterminada. Ateromatosis cálcica aortocoronaria. Acuñamiento anterior de cuerpos vertebrales y T7 y T8.